Tomografía computada de tórax

Hallazgos:
Los dos pequeños nódulos paracisurales del segmento anterior del lóbulo superior derecho no presentan cambios. No se han agregado otros nódulos pulmonares. No se observa linfonodos mediastínicos aumentados de tamaño. Remanente tímico en mediastino anterior sin variaciones. No se observan linfonodos mediastínicos aumentados de tamaño. Cámaras cardíacas de tamaño normal. Catéter de quimioterapia ingresando por subclavia derecha con su extremo distal hacia vena yugular.

Impresión:
Control de osteosarcoma. Pequeños nódulos pulmonares paracisurales estables en tamaño.